HALLAZGOS: Árbol traqueo-bronquial principal permeable. Atelectasias en ambos lóbulos inferiores, mayor a izquierda. Opacidades centrolobulillares en vidrio esmerilado de los lóbulos superiores, asociado nódulos mas densos, a modo ejemplo nódulo subsólido de 8 mm, con un componente solido central de 3 mm rodeado de vidrio esmerilado en el segmento apical del lóbulo superior derecho (imagen 52). Y otro nódulo de similares características, de 6 mm, en segmento apicoposterior del lóbulo superior izquierdo (imagen 57). Nódulo pericisural sólido de 4 mm en el segmento posterior del lóbulo superior derecho (imagen 118). Leve derrame pleural izquierdo, densidad líquida. Corazón de tamaño normal. No se observa derrame pericárdico. Grandes vasos mediastínicos de trayecto y calibre normales. Leve ateromatosis calcificada de aorta torácica. Adenopatía paratraqueal de 11 mm, linfonodos prominentes en cadenas mamarias y prevasculares de hasta 7 mm de eje menor. Destaca disminución de densidad y trabeculado óseo del esqueleto torácico. Fractura del arco costal anterior de la cuarta costilla derecha con incipiente formación de callo óseo y fracturas no consolidadas desde la 8º a la 11º costillas derechas. Además se aprecian fracturas por compresión de los cuerpos vertebrales D6 y D10, sin retropulsión del muro posterior. En la imagen del abdomen superior se aprecian signos de daño hepático, y hepatoesplenomegalia.
IMPRESIÓN: Atelectasias de ambos lóbulos inferiores, mayor a izquierda. Nódulos sub-sólidos en ambos lóbulos superiores, posiblemente de naturaleza inflamatoria. Leve derrame pleural izquierdo. Adenopatías mediastínicas, posiblemente reactivas. Ateromatosis aórtica leve. Fracturas costales derechas y de cuerpos vertebrales D6 y D8.